Informe de TC de tórax

Hallazgos:
Tráquea y bronquios permeables, de calibre conservado. Moderado derrame pleural bilateral, simétrico, con densidad en rango líquido, sin evidentes engrosamientos pleurales asociados. Atelectasia y condensación en ambos lóbulos inferiores, asociado al derrame. Grandes vasos mediastínicos de trayecto normal. Arteriosclerosis aórtica. Aumento de calibre de la porción tubular de la aorta con un diámetro de hasta 4.2 cm. Corazón de tamaño normal. Pericardio sin alteraciones. Linfonodos hiliares y mediastínicos de tamaño normal. No se observan lesiones óseas destructivas. Fracturas costales izquierdas, consolidadas. Sonda enteral avanzada al abdomen.

Impresión:
Derrame pleural bilateral moderado. Condensación y atelectasia en los lóbulos inferiores asociado al derrame. Leve dilatación de aorta ascendente.